Informe de TC de tórax

Hallazgos:
Vía aérea principal permeable. No se observa focos de condensación ni nódulos pulmonares mayores de 3 mm. Dos pequeños nódulos de 2 mm en los lóbulos inferiores calcificados, benignos. Bandas parenquimatosas densas en lóbulo medio y lóbulo inferior izquierdo, de aspecto residual. No se observa derrame pleural. Grandes vasos mediastínicos de trayecto conservado, con placas de ateroma calcificadas parietales aórticas. Corazón de tamaño conservado. Prótesis valvular mitral. Linfonodos mediastínicos de tamaño normal. Tiroides aumentada de tamaño, con algunos nódulos hipodensos bilaterales, el mayor de 12 mm a derecha, con una calcificación. Alambres de estereotomía continuos. Electrodos epicárdicos.

Impresión:
Bocio nodular.